TOMOGRAFÍA COMPUTADA DE TÓRAX
DESCRIPCIÓN DE HALLAZGOS: Tráquea y bronquios principales permeables. Engrosamiento bronquial difuso. No se identifican imágenes de condensación ni nódulos pulmonares mayores de 5 mm. Pequeños nódulos pulmonares bilaterales calcificados de hasta 4 mm, benignos. Opacidades parenquimatosas bibasales de aspecto atelectásico. Grandes vasos mediastínicos de calibre conservado. Aorta marcadamente elongada, con escasas calcificaciones parietales. Pericardio sin alteraciones. Calcificaciones en vasos coronarios. Corazón de tamaño normal. No se observa derrame pleural. No se identifican adenopatías mediastínicas ni axilares. Severa angulación de la columna vertebral a nivel de la unión tóraco-lumbar de vértice posterior, con fusión de algunos cuerpos vertebrales, de aspecto secuelar. La amplitud del canal raquídeo impresiona relativamente conservada. En segmentos visualizados del abdomen se identifican lesiones hipodensas hepáticas de hasta 30 mm y una renal derecha de hasta 25 mm, con densidad líquida, que pueden corresponder a quistes.
IMPRESIÓN: Examen sin evidencias de enfermedad pulmonar difusa. Ateromatosis aortocoronaria. Cambios de aspecto secuelar de la columna tóraco-lumbar.